TC de tórax

Hallazgos:
Árbol traqueo bronquial principal permeable. Focos de relleno alveolar parcheados bilaterales, con algunas áreas de vidrio esmerilado en língula, lóbulo inferior izquierdo. Focos de condensación en el lóbulo superior, lóbulo medio y lóbulo inferior derecho. Engrosamiento septal bilateral liso. Condensación y atelectasia del lóbulo inferior derecho. Moderado derrame pleural izquierdo, con signos de loculación. El líquido pleural en el lóbulo inferior presenta contenido hiperdenso de aspecto hemático. Hidroneumotórax derecho moderado a severo cuantía, que también demuestra extensos signos de loculación. Tubo de drenaje pleural, con su extremo distal a nivel de la región posterosuperior del espacio pleural derecho. Tubo de drenaje pleural izquierdo, con extremo posterobasal. Aumento de la densidad de la pleura parietal derecha, compatible con cambios de pleurodesis. Moderado derrame pericárdico, con densidad espontánea mayor que el agua. Corazón de tamaño normal. No se observa colecciones mediastínicas delimitadas, en este estudio no contrastado. Aumento de la densidad del tejido adiposo mediastínico y líquido libre en mediastino anterior de aspecto postquirúrgico. Catéter venoso subclavio izquierdo, con su extremo distal a nivel de la vena braquiocefálica izquierda. Clips mediastínicos. Válvula protésica tricuspídea. Suturas de esternotomía continuos y bien alineadas. No se observa focos de osteolisis esternal. No se observa lesiones óseas destructivas. Enfisema de partes blandas de la pared torácica a derecha. Clips metálicos en el plano cutáneo en la línea media.

Impresión:
Hidroneumotórax derecho moderado loculado. Moderado derrame pleural izquierdo, con signos de loculación y moderado derrame pericárdico, ambos con contenido hemático. Focos de relleno alveolar bilaterales. Signos de edema pulmonar.